Informe de TC de tórax
Descripción de hallazgos: Árbol traqueo bronquial principal permeable. Pulmones adecuadamente insuflados. Atelectasia subsegmentaria del lóbulo medio. Se identifican tres pequeños nódulos pulmonares de hasta 2.5 mm en el segmento apical del lóbulo superior derecho (imágenes 37 y 43). Se observan dos nódulos menores a 2 mm en el segmento superior del lóbulo inferior derecho (imágenes 143 y 145). Mínimo enfisema pulmonar apical, paraseptal derecho. Leve derrame pleural derecho. Corazón de tamaño normal, Leve derrame pericárdico. Grandes vasos mediastínicos de trayecto y calibre conservados. Adenopatías confluentes mediastínicas pretraqueales y paratraqueales de hasta 13 mm, hiliar izquierda de 12 mm y retrocrurales de hasta 8 mm. Adenopatias axilares y cervicales bajas bilaterales. Esqueleto torácico sin lesiones traumáticas ni inflitrativas evidentes,
Impresión: Poliadenopatías cervicales inferiores axilares y mediastínicas de aspecto neoplásico, plantean cuadro linfoproliferativo como primera posibilidad. Nódulos pulmonares derechos, de naturaleza indeterminada. Atelectasia subsegmentaria del lóbulo medio. Leve derrame pleural derecho y mínimo enfisema pulmonar ipsilateral. Leve derrame pericárdico.